TC DE TÓRAX
HALLAZGOS: Arbol tráqueo bronquial principal permeable. Leve enfisema centrolobulillar y paraseptal bilateral. Atelectasias subsegmentarias en la língula y en ambas bases. No se observan nódulos mayores a 4 mm. Superficies pleurales y pericardio sin alteraciones. Corazón de tamaño normal. Grandes vasos mediastínicos de calibre y trayecto normal. No se observan linfonodos mediastínicos aumentados de tamaño. Cambios degenerativos en los cuerpos vertebrales dorsales. Imágenes hipodensas hepáticas sugerentes de quistes. En el polo superior del riñón izquierdo se observa una imagen redondeada de 63 mm y densidad líquida sugerente de quiste.
IMPRESIÓN: Leve enfisema pulmonar.